Descripción de hallazgos:
Estudio con técnica adecuada, lográndose una buena opacificación de la arteria pulmonar y sus ramas. Se identifican defectos de llene endoluminal sugerentes de trombo a nivel de arterias para los segmentos basal posterior y lateral del lóbulo inferior derecho, basal lateral del lóbulo inferior izquierdo y rama subsegmentaria del LM, de aspecto reciente. Corazón aumentado de tamaño con índice de relación VD/VI menor a 1. El tronco de la arteria pulmonar mide hasta 30 mm de diámetro mayor. Resto de grandes vasos mediastínicos de calibre y trayecto normales. Catéter venoso central derecho con extremo distal en vena cava superior. Derrame pleural bilateral laminar, mayor a derecha. Pericardio sin alteraciones. No se identifican linfonodos mediastínicos aumentados de tamaño. Arbol tráqueo-bronquial principal permeable. Tubo endotraqueal con extremo distal a 31 mm craneal de la carina. Condensaciones-atelectasias que comprometen parcialmente ambos lóbulos inferiores, identificándose áreas focales que no realzan tras la administración de medio de contraste. Esqueleto torácico sin lesiones óseas destructivas ni de aspecto agresivo. Discreta cantidad de líquido perihepático. Sonda enteral con extremo distal avanzado hacia el abdomen.

Impresión diagnóstica:
Signos de tromboembolismo pulmonar agudo bilateral, asociado a signos sugerentes de hipertensión pulmonar secundaria. Las áreas de condensación-atelectasia de los lóbulos inferiores con zonas que no realzan podrían corresponder a zonas de infarto. Controlar.